Descripción de hallazgos:
En el territorio vascular pulmonar no se observan defectos de llene que sugieran trombos. El tronco de la arteria pulmonar de calibre conservado, mide 25 mm. Aorta torácica trayecto y calibre conservado. Placas de ateroma en la pared aórtica. Corazón de tamaño normal. Vía venosa con extremo en vena cava superior. No se observan adenopatías en mediastínicas o hiliares. Tráquea y bronquios permeables. Bronquiectasias en el segmento posterior del lóbulo superior derecho y segmentos basales del lóbulo inferior izquierdo, lóbulo medio y língula. Opacidades nodulares centrolobulillares peribronquiales en este segmento, en el segmento superior del lóbulo inferior derecho, lóbulo medio, língula y en el lóbulo inferior izquierdo compatible con cambio inflamatorios peribronquiales y de la vía aérea distal. Escasos focos de relleno alveolar peribronquiales. En los lóbulos inferiores y LSD se observan áreas de menor densidad que sugiere atrapamiento aéreo. No se observa derrame pleural. Hernia hiatal con ascenso de la unión gastroesofágica y el fondo gástrico en el tórax. Estructura ósea sin lesiones destructivas o infiltrativas.

Impresión:
Examen sin hallazgos sugerentes tromboembolismo pulmonar. Bronquiectasias bilaterales. Signos inflamatorios peribronquiales y de la vía aérea distal similar al estudio previo. Hernia hiatal